TC de tórax

Hallazgos:
Tráquea y bronquios principales permeables. No se observa imágenes de condensación. Pequeños nódulos subpleurales derechos (imagen 83 y 211) y paracisurales derecho (imagen 168) e izquierdo (imagen 214), todos menores de 3 mm. No se observa nódulos sospechosos. Opacidad nodular subpleural de 8 mm en el segmento basal posterior izquierdo, inespecífica, posiblemente hipoventilatoria. Atelectasia en banda en lóbulo superior derecho y lóbulo medio, de aspecto cicatricial. Corazón de tamaño normal. Pericardio sin alteraciones. No se observa derrame pleural. No se identifica adenopatías mediastínicas. Esqueleto torácico sin lesiones óseas infiltrativas ni destructivas.

Impresión:
Sin hallazgos significativos.